TOMOGRAFÍA COMPUTADA DE TÓRAX

DESCRIPCIÓN DE HALLAZGOS:
Arbol tráqueobronquial principal permeable. Existe progresión de la enfermedad pulmonar difusa fibrótica, caracterizada por reticullo intralobulillar, bronquiectasias y bronquiolectasias por tracción, con mayor panalización, que predomina en los segmentos basales y posteriores. Pequeños nódulos pulmonares hasta 4 mm. No se observa derrame pleural ni neumotórax. Corazón de tamaño normal. No se observa derrame pericárdico. Grandes vasos mediastínicos de trayecto normal. Ateromatosis cálcica de aorta y arterias coronarias. El tronco de la arteria pulmonar mide 30 mm. Linfonodos mediastínicos levemente aumentados de tamaño, sin cambios. En porciones visibles de abdomen se observan signos de colelitiasis y un nódulo suprarrenal izquierdo que no ha mostrado cambios respecto a examen de 2012.

IMPRESIÓN DIAGNÓSTICA:
Enfermedad pulmonar difusa fibrótica con patrón UIP, con signos de progresión respecto a estudio previo. Colelitiasis. Nódulo suprarrenal izquierdo sin cambios.